Tomografía computada de tórax

Descripción de hallazgos:
Aorta torácica prominente, con múltiples placas ateromatosas aorta coronarias y de troncos supraaórticos. No se identifican hematomas, sitio de sangrado activo ni flap de disección. Sus principales diámetros son: Segmento Medida (mm) Anillo valvular aórtico 32 Porción sinusal 44 Unión sino-tubular 37 Aorta ascendente proximal 42 Arco aórtico proximal 44 Aorta descendente 47 Tronco de la arteria pulmonar de 39 mm de diámetro. Corazón aumentado de tamaño, a expensas de cavidades izquierdas. Pericardio sin alteraciones Linfonodos mediastínicos de tamaño normal. No se observa derrame pleural Árbol traqueo-bronquial principal permeable. No se identifican imágenes de condensación ni nódulos sospechosos. Quiste de 22 mm en el lóbulo medio. Atelectasias subsegmentarias basal posterior. Esqueleto torácico sin lesiones. Ascenso del hemidiafragma derecho.

Impresión:
Dilatación de la aorta torácica. Ateromatosis aortocoronaria.